TC de tórax

Hallazgos:
Tráquea y bronquios principales permeables. Pulmones bien insuflados, sin imágenes de consolidación, en el lóbulo superior derecho se observa una pequeña opacidad nodular periférica, de aproximadamente 5 mm (imagen 36), que no ha variado respecto a control previo. No se observa nódulos pulmonares sospechosos. En mediastino la aorta y arteria pulmonar son de calibre normales. Corazón de tamaño conservado. No observo adenopatías mediastínicas hiliares ni supraclaviculares. Hay calcificaciones aórticas y coronarias. No se reconoce derrame pleural o pericardico. No observo evidencia de lesiones en ventana ósea.

Impresión:
Ateromatosis aorto coronaria. Pequeño nódulo pulmonar indeterminado, estable.